TC DE TÓRAX
DESCRIPCIÓN DE HALLAZGOS: Vía aérea principal permeable. Condensación y atelectasia que compromete todo el lóbulo inferior izquierdo, asociado a moderado derrame pleural ipsilateral, no evidentes en estudio previo. Algunos fenómenos atelectásicos de menor magnitud en el lóbulo superior izquierdo y en la base pulmonar derecha. Enfisema centro-lobulillar aislado en el lóbulo superior izquierdo. No se identifican nódulos pulmonares mayores de 4 mm. Grandes vasos mediastínicos de calibre y trayecto normales. Corazón de tamaño normal. No se observa derrame pericárdico. Linfonodos paratraqueales superiores e inferiores, prevasculares, paracardíacos derecho y retrocrurales, menores a 10 mm, sin cambios significativos respecto a estudios previos. Esqueleto óseo torácico sin lesiones destructivas evidentes. Resto sin cambios.
IMPRESIÓN DIAGNÓSTICA: Condensación y atelectasia del lóbulo inferior izquierdo, asociado a moderado derrame pleural ipsilateral, no evidentes en estudio previo. Linfonodos mediastínicos sin cambios respecto a exámenes previos.